Informe de TC de tórax

Hallazgos:
Examen técnicamente adecuado, con buena opacificación de la arteria pulmonar y sus ramas. No se observan defectos de llene en el árbol arterial pulmonar compatibles con trombos. Grandes vasos mediastínicos sin alteraciones. Tronco de la arteria pulmonar de 20 mm de diámetro. Cámaras cardiacas de tamaño conservado, con relación VD/VI < 1. Ateromatosis cálcica aórtica. Árbol traqueo-bronquial principal permeable. Pulmones adecuadamente insuflados, sin imágenes de condensación. Opacidades periféricas en vidrio esmerilado lingulares y en los segmentos posteriores del lóbulo inferior derecho, sin cambios significativos. Han aparecido nódulos pulmonares derechos los de mayor tamaño en el lóbulo medio de 4 mm (imagen 145) y en el segmento basal posterior de 5 mm y 10 mm (imagen 178 y 231 respectivamente). Mayor densidad de la opacidad nodular del segmento inferior de la língula. Quiste con contenido aéreo de 10 mm en segmento basal lateral derecho, sin cambios. Ha aparecido moderado derrame pleural izquierdo y leve a derecha, con compromiso cisural. Linfonodos mediastínicos paraaórticos de de hasta 9 mm. Adenopatías hiliares izquierdas de mayor número y tamaño que en estudio previo, algunas parcialmente calcificadas, que disminuyen el lumen de la rama para el lóbulo superior de la arteria pulmonar izquierda. Esqueleto óseo torácico con imágenes escleróticas en algunos cuerpos vertebrales dorsales sin cambios respecto a estudio previo. Lesión osteolítica de la segunda costilla derecha. Calcificaciones en mama derecha sin cambios. Lesiones hipodensas hepáticas múltiples, que no se pueden caracterizar en este protocolo de estudio.

Impresión diagnóstica:
Examen sin evidencias de tromboembolismo pulmonar. Nódulos pulmonares bilaterales de naturaleza indeterminada, aparentemente de reciente aparición a derecha. Adenopatías mediastínicas e hiliares izquierdas, esta últimas de mayor número y tamaño que en estudio previo, que disminuyen el lumen de la rama para el lóbulo superior de la arteria pulmonar izquierda. Opacidades en vidrio esmerilado y reticulares sin cambios significativos. Derrame pleural bilateral mayor a izquierda. Lesión focal osteolítica de la segunda costilla derecha, de naturaleza indeterminada.